Tomografía computada de tórax

Hallazgos:
Adecuado contraste de la arteria pulmonar y sus ramas principales. No se observa defectos de llene sugerentes de trombos. Tronco de la arteria pulmonar de 30 mm. Corazón aumentado de tamaño, a expensas de las cámaras izquierdas. Extensas calcificaciones del anillo mitral. Válvula aórtica protésica. Calcificaciones en arterias coronarias. No se observa derrame pericárdico. Aumento de grosor de las paredes del VI. Aorta torácica de calibre conservado, con placas de ateroma parcialmente calcificadas parietales aórticas. Arteria subclavia derecha aberrante, como variante anatómica. Linfonodos mediastínicos de tamaño normal. Leve cantidad de líquido y burbujas de gas en el mediastino anterior, de aspecto postquirúrgico. No se observa colecciones mediastínicas delimitadas. Vía aérea principal permeable. No se observa focos de condensación ni nódulos sospechosos. Atelectasias bibasales, mayor a derecha. Neumotórax laminar derecho. Tenue vidrio esmerilado bilateral y engrosamiento del intersticio axial. Leve derrame pleural derecho y laminar a izquierda. Alambres de esternotomía bien alineados. Electrodos epicárdicos. Nódulo suprarrenal izquierdo de 18 mm.

Impresión:
Sin evidencias de tromboembolismo pulmonar. Derrame pleural bilateral leve. Algunos signos de congestión pulmonar. Cardiomegalia de predominio izquierdo y leve hipertrofia ventricular izquierda. Atelectasias bibasales. Nódulo suprarrenal izquierdo.